Hallazgos: Árbol tráqueo-bronquial principal permeable. Cateter de quimioterapia con extremo distal en vena cava superior. Grandes vasos mediastínicos de trayecto y calibre normal. Placas de ateroma calcificadas en el arco aórtico. Pulmones bien insuflados. Reticulado intralobulillar de predominio periférico, con algunas áreas de respeto subpleural, asociado a bronquiolectasias y bronquiectasias por tracción, sin cambios significativos respecto a examen previo. No se observan áreas de condensación. No se observa derrame pleural. Las adenopatías hiliares y mediastinicas presentes en examen previo impresionan discretamente disminuidas de tamaño, la mayor de ellas se observa adyacente a la ventana aortopulmonar mide actualmente 3,1 x 0,7cm. Corazón de tamaño normal.
Impresión diagnóstica: Discreta disminución de tamaño de adenopatías hiliares y mediastinicas respecto a examen previo. Enfermedad pulmonar intersticial difusa con elementos de fibrosis, sin cambios respecto a examen previo.